INFORME DE TC DE TÓRAX
HALLAZGOS: Examen técnicamente adecuado, con buena opacificación de la arteria pulmonar y sus ramas. No se observan defectos de llenado en el árbol arterial pulmonar compatibles con trombos. Tronco de la arteria pulmonar de 29 mm de diámetro. Cámaras cardiacas de tamaño conservado, con relación VD/VI menor a 1. Leve derrame pericárdico, sin cambios respecto a estudio previo. No se observan linfonodos mayores de 10 mm. Linfonodo de 5 mm en cadena mamaria interna izquierda. Derrame pleural leve bilateral, mayor a derecha, que ha aumentado levemente respecto a examen previo. Árbol traqueo-bronquial principal permeable. No se observan focos de condensación ni nódulos sospechosos. Disminución de volumen de lóbulos inferiores, asociado a bandas parenquimatosas de aspecto atelectásico en las bases. No se observan lesiones óseas de aspecto agresivo. Pequeño nódulo tiroideo hipodenso derecho. Disminución difusa de la densidad hepática. Aerobilia.
IMPRESIÓN DIAGNÓSTICA: Examen sin evidencias de tromboembolismo pulmonar. Leve derrame pleural y pericárdico.